INFORME DE TC DE TÓRAX

DESCRIPCIÓN DE HALLAZGOS:
Tráquea y bronquios principales permeables, de calibre normal. Tubo traqueal bien posicionado con extremo distal a 48 mm de la carina. Trazas de enfisema centroacinar y leve paraseptal. Atelectasias de los segmentos basales posteriores, laterales y de las prociones de declive de los segmentos superiores de los lóbulos inferiores. Ha aparecido mínimo derrame pleural bilateral, con densidad líquida. Persisten las tenues opacidades nodulares peribronquiales del lóbulo medio y superior derecho, sin cambios. No se identifica neumotórax. Edema del tejido subcutáneo e intermuscular de la región periescapular y pectoral derecha. Fractura conminuta de la clavícula derecha. Adenopatía paraaórtica de similar tamaño (10 mm) Corazón de tamaño normal. Sin derrame pericárdico. Grandes vasos mediastínicos de trayecto y calibre normal. Calcificación y engrosamiento de los velos de la válvula aórtica.

IMPRESIÓN DIAGNÓSTICA:
Atelectasias en segmentos basales posteriores y laterales y superiores de los lóbulos inferiores. Mínimo derrame bilateral. Signos de valvulopatía aórtica. Fractura conminuta de clavícula derecha, edema periescapular y pectoral derecho.